Informe de TC de tórax

Hallazgos:
Vía aérea principal permeable. No se observa focos de condensación. Nódulo sólido subpleural de 5 mm en el segmento superior del lóbulo inferior derecho (imagen 210), sin cambios. Dos nódulos de 2 mm en el segmento anterior del lóbulo superior izquierdo (imagen 185 y 222), sin cambios. No han aparecido nuevos nódulos. Pequeñas calcificaciones en el segmento basal lateral derecho, sin cambios. Superficie pleural sin alteraciones. Corazón de tamaño normal. No hay derrame pericárdico. Marcapasos ubicado en las partes blandas superficiales al músculo pectoral izquierdo, con un electrodo con el extremo distal en el ventrículo derecho. No se observa linfonodos mediastínicos aumentados de tamaño. Cambios quirúrgicos de esófago - entero anastomosis. Espondilosis y discopatías degenerativas multisegmentarias. No se observa lesiones óseas destructivas. El resto del estudio no muestra nuevos hallazgos de relevancia que consignar.

Impresión diagnóstica:
Nódulos pulmonares bilaterales, de naturaleza indeterminada, estables.